TC de tórax

Hallazgos:
Árbol traqueo-bronquial principal permeable. No se observan imágenes de condensación ni nódulos. Algunas imágenes lineales en los aspectos posteriores de ambos pulmones, posiblemente en el contexto hipoinsuflación. Superficies pleurales y pericardio sin alteraciones. Corazón de tamaño normal. Grandes vasos mediastínicos de trayecto y calibre normales. Origen en el arco aórtico de la arteria vertebral izquierda. Algunas placas ateromatosas calcificadas aórticas. No se observan linfonodos mediastínicos aumentados de tamaño. Esqueleto torácico sin lesiones. Espondilosis dorsal. Ascenso del fondo gástrico al mediastino posterior.

Impresión diagnóstica:
Hernia hiatal. Ateromatosis aórtica. Espondilosis dorsal.